Hallazgos:
Árbol tráqueo-bronquial principal permeable. Grandes vasos mediastínicos de trayecto y calibre normal, con algunas calcificaciones en arco aórtico. Pulmones adecuadamente insuflados, sin imágenes evidentes de condensación. Pequeño quiste pulmonar de 11 mm en el segmento basal anterior derecho. Se observan dos nódulos pulmonares calcificados, menores de 3 mm en el segmento anterior del LSI y en el segmento basal lateral izquierdo. Bandas atelectásicas bibasales. No se observa derrame pleural ni neumotórax. No se observa linfonodos mediastínicos mayores de 10 mm. Corazón de tamaño normal.

Impresión diagnóstica:
Examen sin hallazgos patológicos significativos.